Informe de TC de tórax
Descripción de hallazgos: Árbol traqueo-bronquial principal permeable. Pulmones sin imágenes de condensación. Nódulo sólido de 5 mm en el lóbulo inferior derecho, sin cambios. Nódulo calcificado en lóbulo medio. Enfisema centrolobulillar y paraseptal bilateral. Grandes vasos mediastínicos de trayecto y calibre normales. El tronco de la arteria pulmonar mide 21 mm, la aorta ascendente 32 mm y descendente 24 mm. Aorta con calcificaciones parietales. Corazón de tamaño normal. Ha aparecido un leve derrame pleural derecho., con densidad en rango líquido, sin signos de tabicación o evidente engrosamiento pleural. Placas pleurales bilaterales, sin cambios. No se observan linfonodos aumentados de tamaño. Esqueleto torácico sin lesiones patológicas significativas. Cambios posquirúrgicos de esófago-entero anastomosis. Vía venosa en vena cava superior.
Impresión: Leve derrame pleural derecho que no estaba presente en estudios previos. Nódulo derecho de naturaleza indeterminada, sin cambios. Enfisema pulmonar.